Informe de TC de tórax
Hallazgos: Examen técnicamente adecuado, con buena opacificación de la arteria pulmonar y sus ramas. Se observa un defecto de llene central en la arteria pulmonar principal izquierda con extensión a las ramas de los lóbulos superior e inferior izquierdas de predominio periférico , con leve dilatación de las arterias pulmonares mencionadas. Tronco de la arteria pulmonar de 32 mm de diámetro. Cámaras cardiacas izquierdas aumentadas de tamaño, relación VD/VI < 1. Pericardio sin alteraciones. No se observan linfonodos mediastínicos aumentados de tamaño. Derrame pleural moderado a derecha y leve a izquierda. Engrosamiento mucoso bronquial difuso con impactaciones mucosas en los bronquios segmentarios de los segmentos basales de forma bilateral, asociado a algunas atelectasias parciales. Pequeño foco de relleno alveolar en la língula y lóbulo medio. Pulmones con engrosamiento septal liso bilateral y vidrio esmerilado difuso, más acentuado en los lóbulos inferiores y la língula, sugerente de edema pulmonar. Enfisema paraseptal leve y trazas de enfisema centroacinar de en los lóbulos superiores. Algunas calcificaciones dendritiformes en los segmentos apical y posterior del LSD y en el segmento apicoposterior del LSI. Esqueleto torácico sin lesiones traumáticas ni infiltrativas. Cambios degenerativos de la columna dorsolumbar.
Impresión: Hallazgos compatibles con tromboembolismo pulmonar de aspecto reciente izquierdo que compromete la arteria pulmonar principal y se extiende a las ramas de los lóbulos superior e inferior sin signos de sobrecarga de cavidades derechas. Aumento de calibre de la arteria pulmonar, hallazgo que puede estar en contexto de hipertensión pulmonar. Derrame pleural bilateral. Signos de edema pulmonar. Foco de relleno alveolar en la língula y lóbulo medio.. Enfisema pulmonar bilateral. Atelectasias parciales bilaterales. Aumento de tamaño de las cavidades cardiacas izquierdas. Se sugiere controlar una vez resuelto el cuadro agudo.